Descripción de hallazgos:
Tráquea y bronquios permeables, de calibre normal. Tubo traqueal bien situado. Moderado-severo enfisema pulmonar centrolobulillar y paraseptal mayor en los lóbulos superiores. Focos de condensación en segmentos basales de ambos lóbulos inferiores especialmente los posteriores, mayor a derecha, asociado a algunos nódulos centrolobulillares con morfología de árbol en brote. Al comparar con estudio previo han disminuido las imágenes nodulares centrolobulillares han evolucionado hacia los focos de condensación en los lóbulos inferiores descritos. No se observa derrame pleural. Grandes vasos de trayecto conservado. La aorta ascendente mide 35 mm y la aorta descendente 28 mm. El tronco de la arteria pulmonar principal mide 30 mm. Corazón de tamaño normal. Pericardio sin alteraciones. Linfonodos mediastínicos normales. Existe engrosamiento esofágico difuso visualizado en estudio anterior.

Impresión:
Enfisema pulmonar. Hallazgos compatibles con neumonía basal bilateral. Engrosamiento esofágico difuso.